Tomografía computada de tórax
Antecedentes clínicos: Cáncer de colon, estudio de etapificación.
Hallazgos: Vía aérea principal permeable. Engrosamiento difuso de las paredes bronquiales. No se observa focos de condensación ni nódulos de carácter sospechoso. Leve enfisema pulmonar paraseptal. Micronódulos calcificados algunos agrupados y otros dispuestos en patrón ramificado en las bases pulmonares. Tenue mosaico pulmonar bilateral, con menor número estructuras vasculares en las zonas hipodensas. Algunas bandas parenquimatosas y engrosamiento septal periférico bibasal, con aisladas bronquiolectasias por tracción y mínimo retículo. No se observa derrame pleural. Grandes vasos mediastínicos de calibre conservado. Placas de ateroma calcificadas aórticas y en el origen de los troncos supraaórticos. Corazón de tamaño conservado. Calcificación del anillo mitral y en arterias coronarias. No se observa derrame pericárdico. Leve ascenso del hemidiafragma derecho. No se observa adenopatías. No se identifica lesiones óseas destructivas.
Impresión: Sin evidencias de diseminación secundaria. Leve enfisema y mínimos cambios fibróticos pulmonares bilaterales. Ateromatosis aortocoronaria. Algunos signos de bronquiolitis constrictiva.